TOMOGRAFÍA COMPUTADA DE TÓRAX
HALLAZGOS: Examen técnicamente adecuado, con buena opacificación de la arteria pulmonar y sus ramas. No se observan defectos de llene en el árbol arterial pulmonar compatibles con trombos. Tronco de la arteria pulmonar de 31 mm de diámetro. Corazón globalmente aumentada de tamaño, con relación VD/VI < 1. Grandes vasos mediastínicos sin alteraciones. Calcificaciones en las arterias coronarias. No se observan linfonodos mediastínicos mayores de 10 mm. Derrame pleural laminar bilateral, de mayor cuantía a derecha. Leve derrame pericárdico. Árbol traqueo-bronquial principal permeable. No se observan focos de condensación ni nódulos de carácter sospechoso. Engrosamiento septal lineal difuso. Bandas atelectásicas subsegmentarias en ambos lóbulos inferiores, lóbulo medio y língula. Esqueleto torácico sin lesiones traumáticas ni infiltrativas evidentes.
IMPRESIÓN: Examen sin evidencias de tromboembolismo pulmonar. Derrame pleural laminar bilateral, mayor la derecha, y leve derrame pericárdico. Cardiomegalia global, con algunos signos de edema pulmonar. Ateromatosis coronaria.